TC DE TÓRAX
HALLAZGOS: Se obtiene contraste adecuado de la arteria pulmonar y sus ramas. No se observa defecto de llene intraluminal. Tronco de la arteria pulmonar de calibre normal. Cámaras cardiacas de tamaño normal. Relación VD/VI menor a 1. Arbol traqueobronquial principal permeable. Nodulo calcificado de 3,5 mm en el lobulo superior izquierdo, de aspecto residual. Atelectasia redonda en el lobulo inferior derecho. Secuelas de neumonitis actinica en el lobulo superior derecho. No se observa derrame pleural. No se observa linfonodos mediastínicos aumentados de tamaño. Corazón de tamaño normal. Placa ateromatosa en la arteria subcllavia derecha provocando una disminución de aproximadamente un 50% del lumen.
IMPRESIÓN: Examen negativo para tromboembolía pulmonar.